INFORME DE TC DE TÓRAX

DESCRIPCIÓN DE HALLAZGOS:
Corazón y vasos del mediastino de calibre y trayecto normal, calcificaciones del arco aórtico y las arterias coronarias. No hay masas o adenopatías mediastínicas. Tráquea y bronquios principales permeables, pulmones bien insuflados, sin imágenes de condensación ni nódulos sospechosos. Hay un compromiso difuso caracterizado por una tenue opacidad reticular, sin evidencias de panalización. No observo focos de consolidación en el parénquima pulmonar. Hay algunas imágenes de impactación mucosa bronquiolar. No hay derrame pleural ni pericárdico. Leve aumento de tamaño de la tiroides con algunos nódulos del lóbulo derecho.

IMPRESIÓN:
Estudio sin evidencias de diseminación torácica de primario conocido. Ateromatosis aorto-coronaria. Compromiso pulmonar intersticial leve, de patrón no específico. Bocio nodular.